Tomografía computada de tórax
Descripción de hallazgos: Árbol traqueo-bronquial principal permeable. Sin imágenes de condensación ni nódulos sólidos mayores a 3 mm Superficies pleurales y pericardio sin alteraciones. No hay neumotórax ni neumomediastino Corazón de tamaño normal. Grandes vasos mediastínicos de trayecto y calibre normales. Aorta ascendente mide 28 mm , aorta descendente 21 mm y tronco de la arteria pulmonar de 24 mm No se observan linfonodos mediastínicos aumentados de tamaño. Esqueleto torácico sin lesiones.
Impresión: Examen sin hallazgos patológicos.